TOMOGRAFÍA COMPUTADA DE TÓRAX
HALLAZGOS: Árbol traqueo bronquial principal permeable. Leve enfisema centrolobulillar, tenue reticulación subpleural bilateral. Atelectasias subsegmentarias basales bilaterales. No se observan nódulos mayores a 4 mm. Leve derrame pericárdico. Grandes vasos mediastínicos de calibre y trayecto conservado. Extenso neumomediastino de predominio periesofágico que se extiende hasta los planos cervicales. Esófago con medio de contraste en el lúmen, sin extravasación durante el estudio, con imagen sugerente de solución de continuidad en su pared posterior a la altura del arco aórtico. Enfisema de la pared del esógafo torácico y cervical que se entiende hasta el estómago. No se observan colecciones Linfonodos paratraqueales inferiores derechos e izquierdos de hasta 6 mm. Esqueleto torácico sin lesiones óseas traumáticas ni infiltrativas evidentes. Incidentalmente se observa hernia en la línea media supraumbilical. Pequeñas hernias de Bochdalek bilaterales.
IMPRESIÓN: Signos compatibles con perforación del esófago. Enfisema de la pared del esófago. Imagen sugerente de solución de continuidad de pared posterior esofágica, a nivel del arco aórtico, sin extravasación del medio de contraste durante el examen. Extenso neumomediastino.